Informe de TC de tórax
Descripción de hallazgos: Vía aérea permeable. Impactaciones mucosas de la vía aérea periférica de los lóbulos inferiores. Focos parcheados de condensación en los lóbulos inferiores, de distribución peribroncovascular y predominio en los segmentos basales, mayores a izquierda asociados a imágenes de nodulares centrolobulillares confluentes, algunas con patrón de árbol en brote. Superficie pleural lisa. Derrame pleural laminar izquierdo. Corazón de tamaño normal. Grandes vasos del mediastino de calibre normal. No se identifican adenopatías mediastínicas. Esqueleto torácico sin alteraciones.
Impresión: Hallazgos compatibles con neumonía multifocal. Derrame pleural laminar izquierdo.